Informe de TC de tórax
Hallazgos: Árbol traqueo-bronquial principal permeable. Engrosamiento bronquial bilateral difuso con tapones mucosos en bronquios segmentarios y subsegmentarios de lóbulos inferiores, especialmente a derecha. Extenso enfisema pulmonar centrilobulillar y paraseptal bilateral de predominio hacia lóbulos superiores. Opacidades nodulares centrilobulillares bilaterales, de mayor compromiso en lóbulo superior derecho. Atelectasia del lóbulo medio. Opacidad en vidrio esmerilado en el segmento apicoposterior de lóbulo superior izquierdo. Escasas bronquiolectasias en el lóbulo superior izquierdo. Atelectasia y focos de relleno alveolar en el lóbulo inferior derecho, con mayor compromiso de la periferia de los segmentos basales. Atelectasia del segmento basal posterior del lóbulo inferior izquierdo. No se identifica engrosamientos pleurales. Derrame pleural laminar bilateral. Cardiomegalia con leve engrosamiento parietal del ventrículo izquierdo. Grandes vasos mediastínicos de calibre y trayecto normales. Ateromatosis calcificada aortica, subclavia izquierda, tronco arterial braquiocefálico y de arterias coronarias No se identifica adenopatías mediastínicas. Algunos linfonodos calcificados hilares izquierdos Fracturas por aplastamiento del 7ª y 9º cuerpos vertebrales dorsales. Secuelas de fracturas costales anteriores derechas. Leve aumento de tamaño del lóbulo tiroideo derecho, con una lesión nodular hipodensa bien definida en el itsmo de 6 mm.
Impresión: Extenso enfisema pulmonar bilateral. Focos de relleno alveolar y atelectasia del lóbulo inferior derecho con signos de obstrucción bronquial por secreciones. Opacidad en vidrio esmerilado en lóbulo superior izquierdo, que puede ser de origen inflamatorio. Atelectasia parcial del lóbulo inferior izquierdo. Derrame pleural laminar bilateral. Algunos signos de bronquiolitis del lóbulo superior derecho. Atelectasia del lóbulo medio. Ateromatosis calcificada aortica, de vasos suparaórticos y arterias coronarias. Facturas por aplastamiento de los cuerpos vertebrales dorsales.